INFORME DE TC DE TÓRAX
DESCRIPCIÓN DE HALLAZGOS: Árbol tráqueo-bronquial principal permeable, de trayecto conservado. Moderado engrosamiento bronquial bilateral. Nódulo en vidrio esmerilado de 4 mm en segmento basal lateral de lóbulo inferior derecho, peribronquial, posiblemente inflamatorio. Banda atelectásica en segmento lingular y lóbulo inferior izquierdo. No se observan focos de condensación. Grandes vasos mediastínicos de trayecto y calibre normal. La arteria pulmonar mide 23 mm. Calcificaciones parietales de la aorta y de la arteria descendente anterior. No se observa derrame pleural. No se observa linfonodos mediastínicos aumentados de tamaño. Corazón de tamaño normal. No se observa derrame pericárdico. Osteofitos en cuerpos vertebrales torácicos.
IMPRESIÓN DIAGNÓSTICA: Moderados signos inflamatorios bronquiales. Bandas atelectásicas basales izquierdas. Nódulo en vidrio esmerilado segmento basal lateral de lóbulo inferior derecho, posiblemente inflamatorio. Aterosclerosis aórtica y coronaria. Espondilosis.